Antecedentes: TBC tratada. Obs bronquiectasias. Se compara con tomografía del 23 de octubre de 2017.
Hallazgos: Disminución de volumen del lóbulo superior derecho de preferencia en el segmento apical. En su espesor se observan opacidades de ocupación del espacio aéreo de morfología irregular con algunas calcificaciones y bandas fibrosas. Se asocia a leve dilatación bronquial cilíndrica. Estas alteraciones son concordantes con la evolución de las opacidades pulmonares que se observan en el estudio del año 2017. No se identifican lesiones cavitadas o signos de compromiso inflamatorio de la vía aérea distal que sugiera actividad. En el resto del parénquima no se observan focos de condensación o nódulos. Superficies pleurales normales. Aorta torácica y arteria pulmonar de calibre conservado. Corazón de tamaño normal. Linfonodos hiliares y mediastínicos sin alteraciones. Estructura ósea sin lesiones destructivas o infiltrativas.
Impresión: Disminución de volumen, focos de ocupación del espacio aéreo y bandas parenquimatosas cicatriciales en el lóbulo superior derecho que impresionan corresponder a secuelas de su TBC. Leve dilatación bronquial secundaria. No se observan hallazgos categóricos de actividad. Se sugiere controlar.